INFORME DE TC DE TÓRAX
HALLAZGOS: Examen técnicamente adecuado, con buena opacificación de la arteria pulmonar y sus ramas. No se observan defectos de llene en el árbol arterial pulmonar compatibles con trombos. Tronco de la arteria pulmonar de 18.5 mm de diámetro. Cámaras cardiacas de tamaño conservado, con relación VD/VI < 1. Pericardio fino. Grandes vasos mediastínicos de trayecto calibre normales. ateromatosis cálcica del arco aórtico, aorta descendente y troncos supraaórticos. No se observan linfonodos mediastínicos aumentados de tamaño. Algunos linfonodos mediastínicos calcificados. Mínimo derrame pleural izquierdo. Árbol traqueo-bronquial principal permeable. Focos de condensación en segmento basal posterior y lateral del lóbulo inferior izquierdo y segmento lingular superior. Pequeños focos de relleno alveolar basal posteriores del lóbulo inferior derecho. No se observa nódulos sospechosos en parénquima evaluable. Esqueleto torácico sin lesiones destructivas. Cambios degenerativos multisegmentarios de la columna dorsal.
IMPRESIÓN: Examen sin evidencias de tromboembolismo pulmonar. Neumonía del lóbulo inferior izquierdo y língula, asociado a mínimo derrame pleural izquierdo. Ateromatosis aórtica y de troncos supraaórticos.